Informe de TC de tórax

Hallazgos:
Se realizó estudio en fase arterial para aorta, vasos supraaórticos y arterias pulmonares. En el cuello se realizaron cortes tardíos que permite el estudio de vasos venosos. Aorta de calibre normal. Placas de ateroma en el cayado y la aorta descendente, algunas de ellas parcialmente calcificadas. Tronco supraaórtico permeable y de calibre normal. En el territorio vascular pulmonar no se observan alteraciones. Vena cava superior permeable. Corazón de tamaño conservado. Tráquea y bronquios permeables y de calibre normal. Enfisema pulmonar de predominio centrolobulillar, mayor en las regiones superiores. Superficies pleurales normales. Arterias subclavias en la región del hombro de calibres normales y permeables. No se observan procesos expansivos ni colecciones en la pared torácica.

Impresión:
Ateromatosis aortica Enfisema pulmonar.